HALLAZGOS: Vía aérea principal permeable. Opacidades centrolobulillares en vidrio esmerilado en el segmento posterior del lóbulo superior derecho y, en menor medida, en el segmento superior del lóbulo inferior derecho. Foco de condensación alargado periférico peribroncovascular en el segmento apicoposterior del lóbulo superior izquierdo. Densidades en banda de aspecto atelectásico en el lóbulo inferior izquierdo y língula. Leve derrame pleural izquierdo, no se observa neumotórax. Grandes vasos mediastínicos permeables y de calibre conservado. Placas de ateroma calcificadas parietales aórticas y placa hipodensa no significativa en el origen de la arteria subclavia izquierda. Corazón de tamaño normal. Extensas calcificaciones en arterias coronarias. No se observa derrame pericárdico. Tampoco se identifica adenopatías mediastínicas. No se observa lesiones óseas infiltrativas. Cambios degenerativos en columna vertebral.
IMPRESIÓN: Densidades centrolobulillares en vidrio esmerilado en el pulmón derecho, de aspecto inflamatorio. Pequeño foco de condensación del lóbulo superior izquierdo. Leve derrame pleural izquierdo. Ateromatosis aortocoronaria.